TC DE TÓRAX

HALLAZGOS:
Examen limitado por artefactos de movimiento, especialmente en las bases. Vía aérea principal permeable. Derrame pleural bilateral de moderada cuantía, levemente superior a derecha. Opacidades en vidrio esmerilado, bibasales, adyacentes a derrame, y en lóbulo medio. No se observan nódulos pulmonares mayores a 4 mm. de diámetro. Superficie pericárdica sin alteraciones. Corazón de tamaño levemente aumentado. Calcificacion parcial del anillo mitral. Grandes vasos mediastínicos de calibre y trayecto normales. El tronco de la arteria pulmonar mide 30 mm. y la aorta ascendente mide 32 mm. Adenopatía paratraqueal inferior derecha de 10 mm y paratraqueal de 12 mm y retrocrural de 7 mm.. Linfonodos mediastínicos de menos de 10 mm. de diámetro de grupos paratraqueal derecho superior, sub y para-aórticos. Ganglios calcificados parahiliares derechos Esqueleto óseo sin lesión destructiva. Cambios degenerativos de cuerpos vertebrales de segmentos torácicos.

IMPRESIÓN:
Adenopatías mediastínicas inespecificas. Derrame pleural bilateral. Opacidad en vidrio esmerilado que puede guardar relación con edema interticial o cuadro inflamatorio-infeccioso.